TC de tórax
Hallazgos: Sonda enteral avanzada hasta abdomen. Tubo endotraqueal bien posicionado. Árbol tráqueo-bronquial principal permeable. Grandes vasos mediastínicos de trayecto y calibre normal. Calcificaciones parietales aorticas. Enfisema centrolobulillar y paraseptal, de predominio en lobulos superiores. Ganglios hiliares calcificados a derecha. Focos de condensación bibasales. Nódulo de 5 mm en el segmento apical de LSD. Nódulo de 8 mm calcificado en el segmento superior del LID. Nódulo de 5 mm en el segmento anterior del LSD. Dos nódulos de 5 mm en el segmento lateral del LMD. Derrame pleural bilateral, mayor a izquierda. No se observa linfonodos mediastínicos aumentados de tamaño. Corazón de tamaño normal.
Impresión: Enfisema . Condensación basales bilaterales. Derrame pleural bilateral. Nódulos pulmonares de aspecto inespecifico.